TC DE TÓRAX

Hallazgos Tráquea y bronquios fuentes de trayecto y calibre conservado, permeables. No se identifican adenopatías mediastínicas, hiliares ni axilares. Corazón y grandes vasos de aspecto tomográfico habitual. No hay derrame pericárdico. Volúmenes pulmonares conservados. Pequeño nódulo en segmento apical del lóbulo superior derecho, de 3,6 mm. No se observan áreas de opacidades en vidrio esmerilado, masas intraparenquimatosas ni focos de condensación en el resto del parénquima pulmonar. Superficies pleurales de contornos regulares; no hay signos de derrame pleural. El estudio en ventana ósea no demuestra alteraciones.

IMPRESIÓN DIAGNÓSTICA:
Resto del examen sin hallazgos de significado patológico.